Hallazgos:
Gran masa heterogénea, lobulada, de base pleural, centrada en el segmento apical del LII. Se extiende hasta la aurícula derecha a través de la vena lobar inferior ipsilateral, mide 9.3 x 9.6 x 13.5 cm en los ejes anteroposterior, transversal y craneocaudal respectivamente. Árbol tráqueo-bronquial principal permeable. Enfisema centroacinar y paraseptal bilateral, mas evidente en los lóbulos superiores, mayor a derecha. Nódulo ubicado en el segmento posterior del LSD, de 3 mm. Nódulo ubicado en el segmento anterior del LSD de 4 mm. Nódulo ubicado en el segmento superior del LID, de 2 mm. Adenopatías mediastínicas, la mayor ubicada en la región pretraqueal, mide 10.5 mm. Adenopatías hiliares izquierdas. Corazón de tamaño normal, con leve aumento de tamaño de las cavidades izquierdas. No se observa derrame pleural

Impresión diagnóstica:
Gran masa pulmonar izquierda neoplásica que invade la vena pulmonar y aurícula izquierda. Nódulos pulmonares derechos, de naturaleza indeterminada. Adenopatías mediastínicas e hiliares izquierdas. Enfisema pulmonar paraseptal y centroacinar bilateral.